Antecedentes clínicos: Disección, aneurisma de aorta?, prótesis aórtica abdominal operada hace dos meses.
Hallazgos: Aorta torácica permeable y de calibre conservado, con algunas placas de ateroma mixtas parietales. No se observan imágenes parietales hiperdensas ni flap de disección. Orígenes de los troncos supraaórticos permeables. Tronco de la arteria pulmonar de calibre normal. No se observan trombos en la circulación arterial pulmonar. Corazón aumentado de tamaño. Calcificaciones coronarias. Leve derrame pericárdico. No se observan linfonodos mediastínicos aumentados de tamaño. Moderado derrame pleural bilateral, con densidad de agua. Vía aérea principal permeable. Focos de vidrio esmerilado pulmonar bilaterales de distribución en parche. Engrosamiento del intersticio axial y periférico bilateral. Mínimo enfisemas centrolobulillar bilateral. No se observa neumotórax. Nódulos tiroideos bilaterales, el mayor izquierdo de 13 mm. No se observan lesiones óseas destructivas.
Impresión: Signos de edema pulmonar. Vidrio esmerilado bilateral, que puede estar en contexto de edema o ser de origen inflamatorio. Moderado derrame pleural bilateral y leve derrame pericárdico. Ateromatosis aortocoronaria. Nódulos tiroideos. Mínimo enfisema pulmonar.